Informe de TC de tórax

Descripción de hallazgos:
Árbol tráqueo-bronquial principal permeable. No observo imágenes de condensación. Mínimo enfisema paraseptal en el lóbulo superior derecho. Numerosos nódulos sólidos, bilaterales, de distribución al azar, el de mayor tamaño de 10 mm en el lóbulo inferior derecho (imagen 118). Superficies pleurales y pericardio sin alteraciones. Corazón de tamaño normal. Grandes vasos mediastínicos de trayecto y calibre normales. No se observan linfonodos mediastínicos mayores de 10 mm. No identifico lesiones traumáticas ni infiltrativas evidentes en el esqueleto torácico.

Impresión:
Numerosos nódulos pulmonares con las características de implantes secundarios.